Hallazgos: Árbol tráqueo-bronquial principal permeable. Grandes vasos mediastínicos de trayecto y calibre normal. No se observa nódulos pulmonares. Finas bandas atelectasicas en ambos lobulos inferiores. No se observa derrame pleural. No se observa linfonodos mediastínicos aumentados de tamaño. Remanente tímico en mediastino anterior. Corazón de tamaño normal.
Impresión diagnóstica: Examen sin hallazgos de diseminación intratoracica de su enfermedad de base..